Tomografía computada de tórax
Descripción de hallazgos: Tráquea y bronquios principales pemreables. En el parénquima pulmonar, al igual que en el examen previo hay atelectasia pasiva de ambos lóbulos inferiores, sin variación significativa. Pequeñas opacidades nodulares periféricas en el segmento posterior del lóbulo superior derecho, sin variaciones significativas. Derrame pleural bilateral, mayor a izquierda, de similar cuantía que en estudio previo. Aorta y arteria pulmonar de calibre conservado, permeables. Corazón levemente aumentado de tamaño. No hay derrame pericárdico. No observo neumotórax. Resto sin variación significativa. Esófago torácico con dos sondas enterales con extremo distal dirigido hacia el abdomen. Vía venosa central subclavia izquierda, con extremo distal a nivel de vena cava superior.
Impresión: Control de pancreatitis aguda, derrame pleural bilateral y atelectasia pasiva de los lóbulos inferiores, que no ha variado significativamente respecto al control previo.